Informe de TC de tórax

Descripción de hallazgos:
Tráquea y bronquios principales permeables. Pulmones adecuadamente insuflados, no se observa condensaciones. Nódulo sólido poligonal, en la periferia del segmento basal anterior del LID de 5mm (imagen 215), sin cambios. Nódulo sólido en el segmento basal lateral de LID de 3mm (imagen 166), sin cambios. Nódulo sólido en el segmento basal lateral del LII de 3 mm (imagen 207), sin cambios. Nódulo sólido en el segmento medial del LM de 3 mm (imagen 172), sin cambios. Nódulo calcificado en la língula benigno. No se observa derrame pleural ni pericárdico. Aumento de tamaño de la adenopatía en cadena mamaria interna derecha, mide 22 mm (antes 18 mm). Han aparecido al menos otras dos adenopatías en cadena mamaria interna derecha en situación más caudal, la de mayor tamaño de 20 mm. También han aparecido una adenopatía intercostal derecha de 11 mm y una axilar izquierda de 11 mm. La adenopatía paracardíaca derecha, presenta similar tamaño Corazón de tamaño normal. Grandes vasos de calibre y trayecto conservado. Esqueleto torácico sin lesiones destructivas ni infiltrativas evidentes.

Impresión:
Aumento de tamaño de adenopatía mamaria interna derecha ya conocido. Han aparecido nuevas adenopatías en cadena mamaria interna derecha, intercostal derecha y axilar izquierda. Pequeños nódulos pulmonares bilaterales, estables.